HALLAZGOS:
Vía aérea principal permeable, con secreciones en tráquea y bronquio fuente izquierdo. Han disminuido las opacidades en vidrio esmerilado bilateral multifocales, predominando esta mejoría en ambos lóbulos inferiores. Las áreas con patrón "en empedrado" en los lóbulos superiores y en los segmentos superiores de los lóbulos inferiores han disminuido en extensión y densidad. Persiste el leve engrosamiento intersticial (septos interlobulillares) visualizado también en estudios anteriores. Mínimo derrame pleural a izquierda. No se observa neumotórax. Atelectasias subsegmentarias basales bilaterales, mayores a izquierda. Grandes vasos y corazón sin cambios. Dilatación de arterias bronquiales. Dilatación aneurismática de 13 mm adyacente a la aorta descendente proximal, que impresiona dependiente de la arteria bronquial izquierda. No observo linfonodos mediastínicos o hiliares aumentados de tamaño. Hernia hiatal con ascenso del fondo gástrico al tórax. Varices adyacentes al esófago distal y estómago. Se ha retirado el catéter central derecho. Sonda enteral avanzada a abdomen. Esqueleto torácico sin lesiones destructivas.

IMPRESIÓN:
Disminución del compromiso alveolar multifocal. Signos de leve edema intersticial. Aneurisma de arteria bronquial izquierda como hallazgo incidental.